Informe de TC de tórax
Hallazgos: Árbol tráqueo-bronquial principal permeable. Grandes vasos mediastínicos de trayecto y calibre normal. Placas de calcio en la pared aórtica y en arterias coronarias. Pulmones bien insuflados, sin imágenes de condensación. Tenue enfisema centrolobulillar mayor en las regiones superiores. Se observan tres nódulos, uno en el segmento superior del lóbulo inferior derecho de 5 mm y dos nódulos de 4 mm en el segmento superior del lóbulo inferior izquierdo. Además hay algunas opacidades nodulares de 2 y 3 mm. No se observa derrame pleural. No se observan linfonodos mediastínicos o hiliares aumentados de tamaño. Corazón de tamaño normal.
Impresión diagnóstica: Nódulos pulmonares bilaterales de naturaleza indeterminada.